TC de tórax

Descripción de hallazgos:
Árbol tráqueo-bronquial principal permeable. Bronquiectasias cilíndricas con imágenes sugerentes de impactación mucosa, sin cambios Opacidades lineales y nodulares subpleurales en lóbulo inferior izquierdo y lóbulo superior izquierdo, sin variaciones. No se observa derrame pleural. No se observa linfonodos mediastínicos aumentados de tamaño. Grandes vasos mediastínicos de trayecto y calibre normal. Corazón de tamaño normal. Leve dilatación de esófago proximal y medio asociado a engrosamiento concéntrico en su tercio distal y en región cardial.

Impresión diagnóstica:
Engrosamiento de esófago distal y región cardial. Bronquiectasias bilaterales. No se observan variaciones significativas respecto a control previo